Descripción de hallazgos:
Árbol traqueo-bronquial principal permeable. Leve enfisema paraseptal en ambos lóbulos superiores. No se observan imágenes de condensación ni nódulos sospechosos. Superficies pleurales y pericardio sin alteraciones. Corazón de tamaño normal. Grandes vasos mediastínicos de trayecto y calibre normales. No se observan linfonodos mediastínicos aumentados de tamaño. Várices esofágicas. Esqueleto torácico sin lesiones traumáticas ni infiltrativas evidentes. Signos de daño hepático crónico. Numerosos nódulos hepáticos, uno de ellos con realce con medio de contraste. Esplenomegalia leve.

Impresión diagnóstica:
Enfisema paraseptal leve. Várices esofágicas y signos de daño hepático crónico. Lesiones focales hepáticas que se sugiere estudiar dirigidamente con RM.